Informe de TC de tórax

Descripción de hallazgos:
Se observa imagen lineal hipodensa en el borde lateral izquierdo de la tráquea, sobre la escotadura esternal, que protruye 5 mm en la vía aérea y que impresiona secuelar, dado que no se observa una masa o adenopatías a este nivel. El resto del árbol traqueo-bronquial principal permeable. Pulmones adecuadamente insuflados, sin imágenes de condensación ni nódulos mayores a 4 mm. Superficies pleurales y pericardio sin alteraciones. Corazón de tamaño normal. Grandes vasos mediastínicos de trayecto y calibre normales. No se observan linfonodos mediastínicos aumentados de tamaño. Esqueleto torácico sin lesiones traumáticas ni infiltrativas evidentes. Artefacto de movimiento en lóbulos inferiores. No se observan linfonodos cervicales aumentados de tamaño.

Impresión diagnóstica:
Repliegue en la región lateral izquierda de la tráquea cervical, de aspecto secuelar.